TC de tórax
Descripción de hallazgos: Examen técnicamente adecuado, con buena opacificación de la arteria pulmonar y sus ramas. No se observan defectos de llene en el árbol arterial pulmonar compatibles con trombos. Tronco de la arteria pulmonar de 26 mm de diámetro. Cámaras cardiacas de tamaño conservado, con relación VD/VI < 1. Grandes vasos mediastínicos sin alteraciones. No se observan linfonodos mediastínicos aumentados de tamaño. Superficies pleurales y pericardio sin alteraciones. Árbol traqueo-bronquial principal permeable. Extensos focos de condensación en los segmentos apicales y basales posteriores de ambos lóbulos inferiores, asociado a zonas con atenuación en vidrio esmerilado y otros pequeño focos de relleno alveolar circundantes. También hay focos de relleno alveolar de aspecto pseudonodular, con broncograma aéreo en el lóbulo superior derecho, de hasta 40 mm de diámetro. Engrosamiento septal liso de predominio en ambos lóbulos inferiores. Esqueleto torácico sin lesiones.
Impresión: Examen sin evidencias de tromboembolismo pulmonar. Extensos focos de relleno alveolar bilaterales, algunos de ellos de aspecto pseudo nodular asociado algunas opacidades en vidrio esmerilado. Podría estar en contexto inflamatorio-infeccioso. Otras etiologías no son del todo descartables. Engrosamiento septal liso bibasal.